Descripción de hallazgos:
Vía aérea principal permeable. Tubo traqueal a 24 mm de la carina. Atelectasia parcial de los lóbulos inferiores, de menor cuantía que en examen previo. Han disminuido significativamente los focos de condensación parcheados vistos en el examen previo, actualmente corresponden a áreas de vidrio esmerilado. Mínimo engrosamiento septal liso pulmonar bilateral. Derrame pleural bilateral moderado, con densidad de agua, sin signos de loculación, algo mayor que en examen previo. No se observa neumotórax. Grandes vasos mediastínicos permeables y de calibre normal. Corazón de tamaño normal, no se observa derrame pericárdico. Nódulos tiroideos izquierdos. Linfonodo paratraqueal inferior derecho de 13 mm. Sonda enteral avanzada a abdomen. Catéter central izquierdo con extremo distal insinuado en vena cava superior. No se observan lesiones óseas de carácter agresivo.